TC de tórax
Antecedentes clínicos: Obs neumonía.
Hallazgos: Tráquea y bronquios permeables. No se observan focos de condensación ni nódulos mayores 5 mm. Banda parenquimatosa de aspecto residual en la base derecha. Superficies pleurales normales. Aorta torácica y arteria pulmonar de calibre conservado. Corazón normal. Linfonodos hiliares y mediastínicos de tamaño normal. Esófago levemente distendido y con leve engrosamiento concéntrico parietal inferior. Estructura ósea sin lesiones. Pared torácica sin hallazgos.
Impresión diagnóstica: Examen sin evidencia neumonía. Leve engrosamiento de la pared esofágica inferior.